Hallazgos: Vía aérea principal permeable, con engrosamiento difuso de las paredes bronquiales. Algunas bronquiectasias cilíndricas en el lóbulo superior izquierdo, y, en menor medida, en el lóbulo superior derecho y lóbulo medio, con algunas impactaciones mucosas en la vía aérea distal. No se observa focos de condensación ni nódulos pulmonares sospechosos. Nódulo de 5 mm en el segmento anterior del lóbulo superior derecho (imagen 77). Densidades micronodulares centrolobulillares en el lóbulo superior derecho. Imágenes aisladas de enfisema centrolobulillar. Escasas imágenes reticulares en la periferia del lóbulo medio, sin otros elementos de enfermedad pulmonar intersticial. No se identifica derrame pleural. Placas pleurales parcialmente calcificadas en los segmentos anteriores de los lóbulos superiores, la mayor a derecha de 26 x 5 mm y mínimo engrosamiento pleural en el lóbulo inferior izquierdo. Grandes vasos mediastínicos de calibre normal. Calcificaciones parietales aórticas. Corazón de tamaño normal. No se observa derrame pericárdico. No se observa adenopatías mediastínicas. Linfonodos paratraqueales inferiores derechos calcificados. Esqueleto torácico sin lesiones traumáticas ni infiltrativas.
Impresión: Algunas bronquiectasias bilaterales. Placas pleurales bilaterales, inespecíficas. Ateromatosis aórtica.